Hallazgos: Aorta torácica de trayecto y calibre normales. La aorta ascendente mide 30 mm de diámetro y la aorta descendente 24 mm. Troncos arteriales supraaórticos sin alteraciones. Ateromatosis cálcica coronaria. Tronco de la arteria pulmonar de 32 mm de diámetro. Corazón de tamaño normal. Leve cantidad de líquido pericárdico. Árbol traqueo-bronquial principal permeable. Pulmones adecuadamente insuflados, sin imágenes de condensación ni nódulos. Atelectasias subsegmentarias en lóbulos inferiores. No se observa derrame pleural. Linfonodos mediastínicos de tamaño normal. Esqueleto torácico sin lesiones.
Impresión diagnóstica: Ateromatosis cálcica coronaria.